TC de tórax

Hallazgos:
Árbol tráqueo-bronquial principal permeable. Grandes vasos mediastínicos de trayecto y calibre normal. Como variante anatómica se observa nacimiento de carótida común izquierda desde tronco arterial braquiocefálico. Pulmones bien insuflados, sin imágenes de condensación ni nódulos. No se observa derrame pleural. Engrosamiento pleural derecho leve, más probablemente secuelar. No se observa linfonodos mediastínicos aumentados de tamaño. Corazón de tamaño normal.

Impresión diagnóstica:
Engrosamiento pleural derecho leve de aspecto secuelar.